DESCRIPCIÓN DE HALLAZGOS:
Vía aérea principal permeable. No se observa focos de condensación. Nódulos sólidos pulmonares bilaterales, que han aumentado de tamaño respecto a estudio previo. A modo de ejemplo, el nódulo peribroncovascular del segmento superior del lóbulo inferior derecho que previamente media 12 mm actualmente mide 26 mm y el del segmento basal posterior del lóbulo inferior izquierdo que medía 10 mm actualmente mide 20 mm. Pequeños nódulos pulmonares calcificados de aspecto granulomatoso, sin cambios. No se observa derrame pleural. Grandes vasos mediastínicos de calibre conservado, con placas de ateroma parietales aórticas. Corazón aumentado de tamaño, con crecimiento de ambas aurículas. Calcificaciones en arterias coronarias. Linfonodos mediastínicos de tamaño normal. Nódulos tiroideos bilaterales parcialmente calcificados sin cambios. Pequeña hernia diafragmática posterior derecha con contenido adiposo.

IMPRESIÓN:
Nódulos pulmonares bilaterales compatibles con implantes secundarios, de mayor tamaño que en estudio previo. Cardiomegalia. Ateromatosis cálcica aórtica y de arterias coronarias. Bocio nodular.